Tomografía computada de tórax

Hallazgos:
Árbol traqueo-bronquial principal permeable. Múltiples nódulos pulmonares bilaterales sólidos, de los cuales destaca a derecha en el segmento basal posterior del lóbulo inferior derecho un nódulo que mide 13 mm (imagen 207) y a izquierda en el segmento apicoposterior del lóbulo superio, un nódulo de 9 mm (Imagen 56), ambos sin variación de tamaño respecto a estudio previo.El resto de los nódulos se mantiene de similar tamaño. No han aparecido nuevos nódulos. No se observa focos de condensación. Bandas atelectásicas subsegmentarias bibasales, sin cambios. Superficies pleurales y pericardio sin alteraciones. Corazón de tamaño normal. Grandes vasos mediastínicos de calibre y trayecto habitual. Ateromatosis cálcica en el arco aórtico, aorta descendente y en la arteria carótida común izquierda. No se observa linfonodos mediastínicos e hiliares mayores de 10 mm. Hernia hiatal por deslizamiento, con ascenso del fondo gástrico al tórax. Hernia diafragmática posterior derecha con contenido adiposo, sin cambios respecto a estudio previo. Esqueleto torácico sin lesiones traumáticas ni infiltrativas evidentes. Compromiso osteoblástico de cuerpos vertebrales lumbares superiores, de aspecto secundario. Reservorio de quimioterapia en región pectoral derecha, con extremo distal en aurícula derecha. Nódulo hipodenso en el lóbulo tiroideo derecho.

Impresión:
Control nódulos pulmonares bilaterales sin cambios respecto a estudio previo. Ateromatosis cálcica aórtica y de vasos supraaórticos. Hernia hiatal. Nódulo tiroideo derecho.